Tomografía computada de tórax

Descripción de hallazgos:
Árbol traqueo-bronquial principal permeable. Engrosamiento difuso de las paredes bronquiales. Opacidades en vidrio esmerilado difuso bilaterales, algunas centrolobulillares y pequeños focos de relleno alveolar de distribución parcheada, con compromiso peribroncovascular y periférico, mayor hacia los lóbulos inferiores. Superficies pleurales y pericardio sin alteraciones. Corazón de tamaño normal. Calcificación de arterias coronarias. Vasos mediastínicos de trayecto y calibre normales. El tronco de la arteria pulmonar de 29 mm. Ateromatosis cálcica de la raíz aórtica. Adenopatías mediastínicas prevasculares, paratraqueales superiores e inferiores, subaórticas, subcarinales, estas últimas de mayor tamaño miden hasta 34 mm. Adenopatías paraesofágicas derechas que miden hasta 27 mm. Adenopatías hiliares bilaterales, a derecha miden hasta 15 mm y izquierda 14 mm, todas han aumentado de tamaño. Han aumentado de tamaño las adenopatías axilares bilaterales, miden hasta 20 mm. Adenopatías cervicales inferiores y retropectorales bilaterales de hasta 14 mm. Sin lesiones óseas traumáticas ni destructivas. Espondilosis dorsal.

Impresión:
Aumento significativo de tamaño de las adenopatías cervicales, axilares y mediastínicas respecto a estudio previo. Compromiso difuso del parénquima pulmonar, que puede ser de origen inflamatorio- infeccioso. Ateromatosis aorto-coronaria.